Informe de TC de tórax

Descripción de hallazgos:
Aorta torácica de calibre y trayecto conservados. No se identifica flap de disección, hematoma intramural ni dilataciones aneurismáticas. El resto de los grandes vasos mediastínicos no muestran alteraciones. Tronco de la arteria pulmonar de 24 mm de diámetro. Corazón de tamaño normal. No se observan linfonodos mediastínicos aumentado de tamaño. Superficies pleurales y pericardio sin alteraciones. Árbol traqueo-bronquial principal permeable. No se reconocen imágenes de condensación ni nódulos sospechosos. Pequeñas áreas de vidrio esmerilado en el segmento basal lateral del lóbulo inferior izquierdo. Esqueleto torácico sin lesiones traumáticas ni infiltrativas.

Impresión:
Examen sin evidencias patología aórtica aguda. Áreas de vidrio esmerilado basales izquierdas, inespecíficas.